Tomografía computada de tórax

Hallazgos:
Árbol tráqueo bronquial principal permeable. Patrón de atenuación en mosaico en ambos pulmones compatibles con bronquiolitis constrictiva, sin cambios significativos con respecto a controles previos. Han aparecido áreas de atenuación en vidrio esmerilado parchados en ambos pulmones, más evidentes en el lóbulo superior derecho. También han aparecido imágenes nodulares con halo en vidrio esmerilado, la mayoría de ellas con cavitación central. La de mayor tamaño se ubica en el segmento superior del lóbulo inferior derecho y mide aproximadamente 2,8 cm de diámetro. No se observa derrame pleural. No se observa linfonodos mediastínicos aumentados de tamaño. Cámaras cardiacas de tamaño normal. No se observa lesiones óseas.

Impresión:
Hallazgos compatibles con bronquiolitis constrictiva en el contexto de enfermedad injerto de sus huésped. Las lesiones nodulares cavitadas y los focos de atenuación en vidrio esmerilado son compatibles con una complicación infecciosa.